TC de tórax

Hallazgos:
Traquea y bronquios principales permeables. La valoración del parénquima pulmonar se ve limitada por abundantes artefactos de movimiento respiratorio, en estas condiciones no se identifica áreas de condensación ni signos de compromiso intersticial, tampoco nódulos ni masas pulmonares, existe atelectasia pasiva, especialmente en el lóbulo medio, língula y lóbulo inferior izquierdo, en relación a la gran cardiomegalia. Derrame pleural bilateral de leve cuantía mayor a derecha. Moderado derrame pericárdico alcanza a un espesor de 2,5 cm por delante de la aurícula derecha, se asocia a realce lineal de las hojas pericárdicas sin observar nódulos. No hay signos de compresión del ventrículo derecho no del seno coronario. Hay un drenaje hiperdenso que ingresa por vía subcifoídea, tiene su extremo distal por detrás de la aurícula izquierda en ubicación pericárdica. Corazón de aumentado de tamaño en forma importante, por dilatación de las cavidades derechas, alcanzando el ventrículo derecho un diámetro transverso de 6,2 cm, y la aurícula derecha, severamente dilatada tiene un diámetro transverso de 91 mm y antero posterior de 10 cm. El ventrículo de la aurícula izquierda son de calibre normal. El tronco de la arteria pulmonar es de calibre normal. Aorta torácica de calibre normal, como variante anatómica cabe consignar la presencia de una saliente de perfil cónica a nivel del ligamento arterioso compatible con bump. Aumento difuso de la densidad radiológica del tejido adiposo mediastínico , celular subcutáneo y también a nivel retroperitoneal compatible con edema. En los cortes que incluyen abdomen, llama la atención un aumento de tamaño del hígado, el cual muestra bordes romos, de aspecto congestivo. La vena cava inferior se ve dilatada en grado severo. Hay algunas imágenes hipodensas compatibles con adenopatías en torno al tronco celíaco. No observo adenopatías mediastínicas.

Impresión:
Control de derrame pericárdico, actualmente de moderada cuantía y signos de taponamiento cardiaco. Cardiomegalia severa, dilatación de cavidades derechas que predominan en la aurícula derecha. Hígado de aspecto congestivo. Adenopatías en tormo al tronco celíaco.